TC de tórax
Hallazgos: Tráquea y bronquios permeables. Tubo endotraqueal con su extremo distal a 47 mm de la carina. Pequeños focos de relleno alveolar y opacidades nodulares en el segmento anterior de lóbulo superior derecho, asociado a algunas imágenes de aspecto quístico y bronquiectasias, de mayor tamaño que en examen previo. También han aparecido nuevos focos de relleno alveolar y vidrio esmerilado apicales derechos, en los segmentos basales del LID y región perihiliar del LM. En particular las bronquiectasias del lóbulo medio actualmente presentan ocupación por contenido hipodenso. Neumomediastino de similar cuantía que en estudio previo, asociado a líquido y aumento de la atenuación del tejido adiposo. Se ha definido una colección mediastínica paracardíaca derecha, con algunas burbujas de gas en su interior. que mide 67 x 35 x 100 mm, en sus diámetros anteroposterior, transverso y longitudinal respectivamente. Derrame pleural bilateral, que ha disminuido a derecha y aumentado a izquierda. Atelectasias pasivas basales sin cambios. Neumotórax derecho de menor cuantía. Tubos de drenaje pleural derechos con extremos distales en la región apical. Corazón de tamaño normal. Derrame pericárdico leve. Persiste imagen de trombo de la vena braquiocefálica derecha, actualmente aspecto subagudo. Algunos linfonodos mediastínicos de hasta 10 mm paratraqueales bilaterales, sin cambios. Disminución del enfisema de las partes blandas de la pared torácica lateral derecha. Esqueleto torácico sin lesiones traumáticas ni infiltrativas evidentes. Drenaje cervical anterior, sin cambios de posición. Catéter venoso central izquierdo con extremo distal en vena cava superior Sonda enteral avanzada al abdomen.
Impresión diagnóstica: Aparición de una colección mediastínica paracardíaca derecha. Compromiso alveolar multifocal pulmonar derecho según lo descrito, de aspecto inflamatorio-infeccioso. Derrame pleural bilateral de menor cuantía derecha y mayor a izquierda. Disminución del neumotórax derecho. Resto sin variaciones significativas.